Tomografía computada de tórax
Hallazgos: Aorta toráxica y troncos supra-aórticos de trayecto y calibre normales. A nivel de la arteria pulmonar y sus ramas no se observan defectos de llene sugerentes de trombos. Ausencia de la vena cava inferior por sobre las venas renales, con continuación en la vena ácigos, la cual se observa dilatada junto con la hemi-ácigos. Las venas suprahepáticas drenan a la aurícula derecha. Cámaras cardiacas de tamaño normal, sin desviación de septo y con relación VD/VI menor a 1. Árbol tráqueo-bronquial principal permeable. Pulmones bien insuflados, sin imágenes de condensación ni nódulos. No se observa derrame pleural. No se observan linfonodos mediastínicos aumentados de tamaño. En cortes abdominales se observan múltiples esplenúnculos.
Impresión: Interrupción de la vena cava inferior con continuación en la vena ácigos. Poliesplenia.